TOMOGRAFÍA COMPUTADA DE TÓRAX
HALLAZGOS: Bronquiectasis cilíndricas bilaterales mayor en los lóbulos inferiores con impactación mucosa de la vía aérea. No se observan focos de condensación. Patrón de perfusión en mosaico del parénquima pulmonar compatible con bronquiolitis constrictiva. No se observa derrame pleural. Grandes vasos de trayecto normal. La aorta ascendente mide 37 mm. y la aorta descendente 26 mm. El tronco de la arteria pulmonar principal mide 30 mm. Cateter subclavio izquierdo con su extremo distal en vena cava superior. Corazón de tamaño normal. Pericardio sin alteraciones. Linfonodos hiliares y mediastínicos normales. Vía venosa con extremo en vena cava superior. Dos linfonodos axilares derechos aumentados de tamaño de 16 y 29 mm. de diámetro que, uno de ellos presente en el examen anterior y otro que era parcialmente visible y aparentemente tendría similar tamaño.
IMPRESIÓN: Bronquiectasias bilaterales.